TC de tórax
Hallazgos: Arbol tráqueo-bronquial principal permeable. No se observan imágenes de condensación ni nódulos. Pequeño quiste del espacio aéreo en el lóbulo superior izquierdo. Leve engrosamiento pleural bilateral en ambos ápices pulmonares, de aspecto cicatricial. Corazón de tamaño normal. Grandes vasos mediastínicos de trayecto y calibre normales. Pequeña placa marginal de ateroma calcificado en el arco aórtico. No se observan linfonodos mediastínicos aumentados de tamaño. Cambios degenerativos de columna. Acuñamiento de cuerpos vertebrales T11 a L1
Impresión: Acuñamiento cuerpos vertebrales inferiores y cambios degenerativos. Aterosclerosis aórtica leve.